TC de tórax

Hallazgos:
Traquea y bronquios permeables y de calibre normal. Condensación subpleural basal posterior izquierda. Pequeño nódulo pulmonar en el segmento antero medial del lóbulo inferior izquierdo de 3 mm. Imagen quística de 7 mm, aislada, en el lóbulo superior derecho. El tronco de la arteria pulmonar principal mide 24 mm. Dilatación de arterias bronquiales. Corazón de tamaño normal. Linfonodos mediastínicos sin alteración. En el abdomen destaca disminución de volumen del lóbulo hepático izquierdo y nodularidad del contorno hepático. Bazo aumentado de tamaño.Colaterales portosistémicas. En el lóbulo tiroídeo izquierdo se observa un nódulo con calcificación periférica de 15 mm.

Impresión diagnóstica:
· Sin evidencias de fibrosis pulmonar. · Discreta atelectasia basal posterior izquierda. · Pequeño nódulo pulmonar izquierdo de naturaleza indeterminada. · Dilatación de arterias bronquiales. · Signos de daño hepático crónico e hipertensión portal. · Nódulo tiroídeo izquierdo.